Informe de TC de tórax
Hallazgos: Tráquea y bronquios principales permeables. No se observa imágenes de condensación. Atelectasias subsegmentarias en lóbulos inferiores. Imagen quística de 17 mm en segmento basal anterior del lóbulo inferior derecho. No se observa derrame pleural ni neumotórax. Leve aumento de calibre de la aorta ascendente de hasta 40 mm. Placas de ateroma calcificadas parietales en troncos supraaórticos y aorta torácica, de predominio en el arco. No hay calcificación de aorta ascendente. Calcificación moderada del arco y segmento descendente. Tronco de la arteria pulmonar de calibre normal. Corazón de tamaño normal. Extensas calcificaciones en arterias coronarias. Linfonodos mediastínicos de tamaño normal.
Impresión: Ateromatosis cálcica aórtica, de troncos supraaórticos y arterias coronarias. Leve dilatación de la aorta ascendente.